Tomografía computada de tórax
Descripción de hallazgos: Árbol tráqueo-bronquial principal permeable. Grandes vasos mediastínicos de trayecto y calibre normal. Escasas calcificaciones parietales aórticas. Pulmones bien insuflados, sin sombras de condensación. Nódulo en vidrio esmerilado de 5 mm en segmento apical del lobulo superior derecho. Nódulo de 4 mm en el segmento anterior del LID adyacente al hilio Patrón reticular periférico que alterna con parénquima normal y focos de panalización de predominio en los lóbulos inferiores No se observa derrame pleural. No se observa linfonodos mediastínicos aumentados de tamaño. Corazón de tamaño normal. Nódulo suprarrenal izquierdo de 16 mm. con densidad en rango adiposo.
Impresión diagnóstica: Enfermedad intersticial difusa de patron compatible con UIP. Nódulos pulmonares derechos de naturaleza indeterminada. Adenoma suprarrenal izquierdo.